Hallazgos: Examen técnicamente adecuado, con buena opacificación de la arteria pulmonar y sus ramas. No se observan defectos de llene en el árbol arterial pulmonar compatibles con trombos. Tronco de la arteria pulmonar de 26 mm de diámetro. Cámaras cardiacas de tamaño conservado, con relación VD/VI < 1. Grandes vasos mediastínicos sin alteraciones. No se observan linfonodos mediastínicos aumentados de tamaño. Superficies pleurales y pericardio sin alteraciones. Árbol traqueo-bronquial principal permeable. Bandas atelectasicas subsegmentarias bibasales y lingulares. No se observa imágenes de condensación. Se identifican dos nódulos poligonales de 5 mm en el segmento posterior del LSD y en el superior del LII (imágenes 114 y 181) que pueden corresponder a linfonodulos. No se observa nódulos sospechosos. Pequeña hernia hiatal. Esqueleto torácico sin lesiones traumáticas ni infiltrativas evidentes.
Impresión diagnóstica: Examen sin evidencias de tromboembolismo pulmonar. Atelectasias subsegmentarias bibasales y lingular.